TOMOGRAFÍA COMPUTADA DE TÓRAX
DESCRIPCIÓN DE HALLAZGOS: Árbol tráqueo-bronquial principal permeable. Grandes vasos mediastínicos de trayecto y calibre normales. Calcificaciones parietales aòrticas, predominantes sobre su arco Pulmones bien insuflados, sin sombras de condensación. Enfisema bilateral panacinar de predominio apical. Engrosamiento intersticial subpleural y cisural de preferencia en pulmón derecho. Múltiples nódulos parenquimatosos, siendo el mayor de ellos de 9 mm alojado en posición subpleural del segmento basal lateral izquierdo No se observa derrame pleural. Engrosamiento pleural derecho en segmentos basales posterior y lateral. No se observan linfonodos mediastínicos aumentados de tamaño. Corazón de tamaño normal. Calcificaciones de ambas coronarias, de arterias descendente anterior y circunfleja, además de un velo de válvula aòrtica. En porción abdomina,l incluida en adquisición, se observa: Vesícula biliar distendida con contenido litiásico calcificado, sin signos inflamatorios. En riñón izquierdo, quiste de aspecto simple, de 6 cm de diámetro.
IMPRESIÓN DIAGNÓSTICA: Enfisema pulmonar. Nódulos pulmonares multiples de naturaleza no determinable. Ateromatosis calcica de arterias aorta y coronarias. Colelitiasis. Quiste renal izquierdo.